TC de tórax

Descripción de hallazgos:
Vía aérea central permeable. No se observa focos de condensación. Densidades reticulares periféricas subpleurales de predominio en los lóbulos inferiores de leve cuantía asociado a algunas bronquiolectasias por tracción. Estas últimas predominan en el lóbulo inferior derecho. No se observa panalización. Pequeños nódulos pulmonares bilaterales de hasta 4 mm. Enfisema centrolobulillar escaso de predominio a derecha. Superficies pleural y pericárdica sin alteraciones. Grandes vasos mediastínicos de trayecto y calibre normales. Corazón de tamaño normal. No se observa adenopatías mediastínicas. Linfonodo hiliar derecho de 8 mm. Esqueleto sin lesiones destructivas. Cambios degenerativos de la columna dorsolumbar. Hemangioma óseo en cuerpo vertebral dorsal medio. Pequeña hernia diafragmática posterior derecha con contenido adiposo.

Impresión:
Leve enfermedad pulmonar intersticial con escasos elementos de fibrosis. Pequeños nódulos pulmonares bilaterales de naturaleza indeterminada. Escaso enfisema pulmonar. Adenopatía hiliar derecha, inespecífica.